Hallazgos:
Adecuada opacificación de la arteria pulmonar y sus ramas principales, no identificando defectos de llene sugerentes de tromboembolismo pulmonar. Corazón de tamaño conservado, con normal relación de las cámaras ventriculares. Tronco de la arteria pulmonar de calibre normal, mide 25 mm. Aorta torácica con escasas calcificaciones en el arco y aorta descendente. Pequeña calcificación en origen de la arteria subclavia derecha. Pericardio fino, sin derrame. Pequeños defectos diafragmáticos posteriores bilaterales (hernias de Bochdalek), sin signos de complicación. No se aprecia derrame pleural. Vía aérea central principal permeable. No se observan focos de condensación ni nódulos sospechosos. Bandas atelectásicas bibasales mayores a izquierda. Linfonodos mediastínicos, hiliares y axilares menores de 10 mm. Esqueleto torácico sin lesiones agresivas evidentes. Cambios degenerativos en columna dorsal y quistes subcondrales en ambas cabezas humerales. En segmentos visibles del abdomen se observa un quiste renal derecho de 48 mm y divertículos colónicos.

Impresión diagnóstica:
Estudio sin evidencias de tromboembolismo pulmonar. Leve ateromatosis aórtica y de vasos supraaórticos. Hernias de Bochdalek. Diverticulosis colónica.